Hallazgos:
Árbol tráqueo-bronquial principal permeable. Atelectasias parciales bilaterales de los lóbulos inferiores y bandas atelectásicas bilaterales. En el segmento lateral del lóbulo medio se observan dos nódulos sólidos de 6 mm (imagen 89) y de 4 mm (imagen 100). En el segmento anterior del lóbulo superior izquierdo se observa un nódulo parcialmente calcificado de 3 mm (imagen 58). Moderado derrame pleural bilateral, el izquierdo con un componente cisural. Derrame pericárdico moderado. Corazón de tamaño normal. Calcificaciones coronarias. Grandes vasos mediastínicos de calibre y trayecto normales. Linfonodo subaórtico de 6 mm, linfonodo paratraqueal inferior derecho de 7 mm y linfonodo subcarinal de 10 mm. Esqueleto torácico sin lesiones óseas traumáticas ni infiltrativas evidentes.

Impresión diagnóstica:
Nódulos pulmonares bilaterales de naturaleza indeterminada. Moderado derrame pleural bilateral y moderado derrame pericárdico. Atelectasias bilaterales.